Informe de TC de tórax
Descripción de hallazgos: Examen técnicamente adecuado. No se observan defectos de llene en el árbol arterial pulmonar principales ni en sus ramas. Tronco de la arteria pulmonar de calibre normal (mide 26 mm). Corazón de tamaño normal. La relación VD/VI es menor a 1. Quiste epicárdico conocido, sin cambios. Superficies pleurales y pericárdicas sin alteraciones. Grandes vasos mediastínicos de trayecto y calibre normales. No se observan linfonodos mediastínicos mayores de 10 mm. Vía aérea principal permeable Leve enfisema paraseptal en LSD. No se observan imágenes de condensación ni nódulos mayores a 4 mm.
Impresión: Examen sin evidencias de tromboembolía pulmonar. Leve enfisema paraseptal de lobulo superior derecho.